Informe de TC de tórax

Hallazgos:
Árbol tráqueo-bronquial principal permeable. Los nódulos pulmonares sólidos bilaterales presentan discreto menor diámetro. Por ej un nódulo apical derecho que medía 15 mm actualmente mide 13 mm. Otro basal izquierdo de 17 mm actualmente mide 15 mm y un nódulo de 11 mm, mide 10 mm. No han aparecido nuevos nódulos. No se observa derrame pleural ni neumotórax. Grandes vasos mediastínicos de trayecto y calibre normales. La aorta ascendente mide 33mm; en tanto que su porción descendente alcanza los 25 mm, y presenta algunas placas ulceradas, sin cambios. El tronco de la arteria pulmonar mide 24mm. No se observa paso de medio de contraste en vena yugular interna izquierda. No se observa linfonodos mediastínicos aumentados de tamaño. Corazón de tamaño normal. Nódulos tiroídeos de similar tamaño y densidad. Reservorio de quimioterapia en margen anterior de músculo pectoral mayor izquierdo, con extremo de catéter en tronco braquiocefálico ipsilateral. Esqueleto toráxico sin lesiones.

Impresión:
Control de Ca de colon con discreto menor diámetro de los nódulos pulmonares al comparar con examen del Enero.